TC DE TÓRAX
HALLAZGOS: Prótesis mecánica valvular aórtica y recambio de aorta ascendente. Sin signos de sangrado ni pseudo aneurismas. No se observa colecciones mediastínicas. Disección aórtica desde el arco aórtico hasta los segmentos abdominales visibles, con falso lumen permeable y sin signos de rotura ni dilatación significativa. Tronco arterial braquiocefálico y carótida común izquierda se originan del lumen falso, y se encuentran permeables y sin disección. Subclavia izquierda se origina en el lumen verdadero, presenta disección con flujo a distal sin cambios. Arterias coronarias permeables. No se observa derrame pleural ni pericárdico. Corazón de tamaño normal. Tráquea y bronquios principales permeables. Pulmones sin focos de condensación ni nódulos mayores de 4 mm. Bronquiectasia y algunos cambios fibróticos del segmento superior del lóbulo inferior izquierdo. No se aprecia linfonodos mediastínicos aumentados de tamaño. Alambres de esternotomía continuos. Pequeños elementos de densidad metálica en el mediastino superior.
IMPRESIÓN: Disección aórtica con recambio valvular aórtico y de aorta ascendente, disección residual del arco hacia distal y disección subclavia izquierda permeables y sin variaciones significativas en relación al estudio previo.